Hallazgos: Examen técnicamente adecuado, con buena opacificación de la arteria pulmonar y sus ramas. No se observan defectos de llene en el árbol arterial pulmonar compatibles con trombos. Tronco de la arteria pulmonar de 26 mm de diámetro. Cámaras cardiacas de tamaño conservado, con relación VD/VI < 1. Grandes vasos mediastínicos sin alteraciones. Placas de ateroma calcificadas aorticas, coronarias y de troncos supraaórticos. Árbol traqueo-bronquial principal permeable. Densidades reticulares hacia las bases sugerentes de fibrosis inespecífica. Imagen quística de 11 mm en segmento lateral del lóbulo medio derecho. Nodulo sólido de 4 mm, adosado, en el segmento basal lateral del lóbulo inferior izquierdo. No se observan linfonodos mediastínicos aumentados de tamaño. Superficies pleurales y pericardio sin alteraciones. Esqueleto torácico sin lesiones traumáticas ni infiltrativas evidentes.
Impresión: Examen sin evidencias de tromboembolismo pulmonar. Ateromatosis cálcica de aorta torácica, coronarias y troncos supraaórticos.